TC de tórax

Descripción de hallazgos:
Árbol traqueo bronquial principal permeable. Atelectasia pasiva de segmentos basales de ambos lóbulos inferiores. No observo nódulos ni masas pulmonares. Derrame pleural bilateral de moderada cuantía, sin realce de las hojas pleurales. No observo adenopatías mediastínicas. Aorta y arteria pulmonar de calibre normal. Corazón de tamaño normal. Pequeñas adenopatías de hasta 5 mm paracardiacas. Arteria pulmonar de calibre normal permeable.

Impresión:
Pequeñas adenopatías paracardiacas anteriores. Derrame pleural bilateral.